Tomografía computada de tórax
Hallazgos: Árbol tráqueo-bronquial principal permeable. Grandes vasos mediastínicos de trayecto y calibre normal. Calcificaciones aórticas parietales. Opacidades en vidrio esmerilado de distribución difusa, con predominio basal, asociado a opacidades lineales periféricas, bronquiectasias y bronquioloectasias por tracción. No se identifican áreas de panalización. Las áreas de fibrosis tienen distribución parcheada y comprometen tanto las regiones centrales como periféricas No se observa derrame pleural. Nódulo de 6 mm en segmento anterior de LSD. Tres nódulos de hasta 5 mm en segmento lateral de LM. Nódulo de 5 mm en segmento apicoposterior de LSI. Linfonodos mediastínicos prominentes, menores de 10 mm. Corazón de tamaño normal.
Impresión: Enfermedad pulmonar difusa con evidencia de fibrosis sin patrón típico de UIP. En el diagnóstico diferencial considerar una NSIP y una neumonitis por hipersensibilidad crónica. Nódulos pulmonares de naturaleza indeterminada.